Tomografía computada de tórax
Hallazgos: En el territorio vascular pulmonar se observan defectos de llene segmentarias bilaterales, compatibles con trombos. Tronco de la arteria pulmonar de calibre normal, mide 23 mm. Corazón de tamaño normal. La relación VD - VI es menor de 1. No se observan trombos intracavitarios. Aorta torácica trayecto y calibre conservado. No se observan adenopatías hiliares o mediastínicas. Tráquea y bronquios permeables. No se observan focos de condensación. Banda atelectásicas subsegmentarias basales bilaterales mayor derecha. No se observa derrame pleural. Estructura ósea sin lesiones destructivas o infiltrativas.
Impresión: Hallazgos compatibles con tromboembolismo pulmonar segmentario sin signos de sobrecarga derecha.